TC de tórax

Hallazgos:
Adecuado contraste de la arteria pulmonar y sus ramas, no se observa defectos de llenado que sugieran trombos. Tronco de la arteria pulmonar de calibre normal. Corazón de tamaño conservado, no se observa derrame pericárdico, tampoco derrame pleural. Linfonodos mediastínicos normales. Vía aérea principal permeable. No se observa focos de condensación ni nódulos pulmonares. Sin lesiones óseas de carácter agresivo.

Impresión diagnóstica:
Sin evidencia de tromboembolia pulmonar.